TC DE TÓRAX

HALLAZGOS:
Examen técnicamente adecuado. Persiste extenso defecto de llene a nivel de ambas arterias pulmonares principales y de prácticamente todas las arterias segmentarias en forma bilateral, sin cambios significativos respecto al estudio previo. Destaca en el presente control menor representación de las arterias para el segmento posterior del LSD y mayor representación de las arterias para el segmento superior y segmentos basales del LID. En el presente control destaca discreta mayor dilatación del tronco de la arteria pulmonar, mide 35 mm (antes 33 mm). Cámaras cardiacas de tamaño conservado, con relación VD/VI mayor a 1. Impresiona existir a nivel del apex del ventrículo derecho, imagen hipodensa sugerente de trombo intracavitario. Grandes vasos mediastínicos sin alteraciones. No se observa linfonodos mediastínicos aumentados de tamaño. Superficies pleurales y pericardio sin alteraciones. Árbol traqueo-bronquial principal permeable. Pulmones adecuadamente insuflados, sin imágenes de condensación ni nódulos mayores a 4 mm. Pequeñas opacidades en vidrio esmerilado, de base pleural, en los segmentos anteriores de ambos lóbulos superiores

IMPRESIÓN DIAGNÓSTICA:
Control de tromboembolismo pulmonar masivo bilateral, según lo descrito. Aumento del diámetro de la arteria pulmonar. Imagen sugerente de trombo en el ventrículo derecho. Opacidades en vidrio esmerilado de base pleural en ambos lóbulos superiores, sugerentes de pequeños infartos pulmonares.